Antecedentes: Dolor torácico.
Descripción de hallazgos: En el territorio vascular pulmonar no se observan defectos de llene que sugieran trombos. Tronco de la arteria pulmonar aumentada de calibre, mide 37 mm. Corazón de tamaño normal. La relación VD - VI es menor de 1. Stent en arteria DA y arteria diagonal. Aorta torácica de trayecto y calibre conservado, sin evidencia de hematoma intramural o disección. No se observan placas de ateroma ulceradas. No se observan adenopatías hiliares o mediastínicas. Hernia hiatal por deslizamiento. Parénquima pulmonar sin focos de condensación o nódulos sospechosos. Opacidades hipoventilatorias posteriores bilaterales. No se observa derrame pleural. Estructura ósea sin lesiones destructivas o infiltrativas. Pequeño quiste de la cola de páncreas de 15 mm
Impresión diagnóstica: Examen sin hallazgos sugerentes de tromboembolismo pulmonar o enfermedad aórtica aguda. Aumento de calibre del tronco de la arteria pulmonar sospechoso de hipertensión pulmonar. Hernia hiatal por deslizamiento. Quiste pancreático.